Hallazgos:
Árbol traqueo-bronquial principal permeable. No se observa foco de condensación ni nódulos sospechosos. No se observa derrame pleural ni pericárdico. Corazón de tamaño normal. Grandes vasos mediastínicos de calibre conservado. Ateromatosis aórtica y de vasos supraaórticos. No se observan linfonodos mediastínicos mayores de 10 mm. Esqueleto torácico sin lesiones destructivas. Cambios degenerativos en la columna dorsal. Disminución difusa de la densidad hepática. Vía biliar dilatada, mide hasta 9 mm en el colédoco, afinándose hacia distal.

Impresión:
Ateromatosis aórtica y de vasos supraaórticos. Esteatosis hepática.